Tomografía computada de tórax
Hallazgos: Vía aérea principal permeable. No se observa focos de condensación ni nódulos pulmonares sospechosos. Mínimo enfisema para septal en lóbulos superiores. No se observa derrame pleural. Grandes vasos mediastínicos de calibre y trayecto conservados. Corazón de tamaño normal. Linfonodos mediastínicos normales. Tiroides heterogénea, aumentada de tamaño, con algunas áreas hipodensas. Esqueleto torácico sin lesiones destructivas.
Impresión diagnóstica: Bocio. Resto del examen sin hallazgos significativos.